Hallazgos. En el territorio vascular pulmonar no se observan defectos de llene que sugieran trombos. El tronco de la arteria pulmonar de calibre normal. Corazón aumentado de tamaño a expensas de las cavidades izquierdas. Aterosclerosis aórtica y coronaria. Vía venosa en vena cava superior. Linfonodos mediastínicos de tamaño normal. Pulmones hipoinsuflados. Tráquea y bronquios permeables. Derrame pleural bilateral, levemente mayor a izquierda, con densidad en rango líquido, sin signos de tabicación. Atelectasia pasiva de lóbulos inferiores asociado al derrame. No se observan focos de condensación ni nódulos sospechosos. Estructura ósea sin lesiones.
Impresión: Examen sin hallazgos sugerentes de tromboembolismo pulmonar. Derrame pleural bilateral leve. Atelectasia pasiva de lóbulos inferiores asociado al derrame. Cardiomegalia.